INFORME DE TC DE TÓRAX

DESCRIPCIÓN DE HALLAZGOS:
Examen técnicamente adecuado, con buena opacificación de la arteria pulmonar y sus ramas, con artefactos de movimiento en ambos lóbulos inferiores. No se observan defectos de llene en el árbol arterial pulmonar compatibles con trombos. Tronco de la arteria pulmonar de 26 mm de diámetro. Cámaras cardiacas de tamaño conservado, con relación VD/VI < 1. Grandes vasos mediastínicos sin alteraciones. No se observan linfonodos mediastínicos aumentados de tamaño. Superficies pleurales y pericardio sin alteraciones. Árbol traqueo-bronquial principal permeable. Algunas bronquiectasias cilíndricas bilaterales. Opacidades en vidrio esmerilado perihiliares peribroncovasculares y algunas más periféricas. Pequeños nódulos centrolobulillares asociados a imágenes en árbol en brote en ambos lóbulos inferiores, con condensaciones parcheadas posteriores bibasales. Esqueleto torácico sin lesiones traumáticas ni infiltrativas evidentes.

IMPRESIÓN:
Examen sin evidencias de tromboembolismo pulmonar. Compromiso parenquimatoso pulmonar bilateral sugerente de proceso inflamatorio infeccioso en evolución.